Tomografía computada de tórax
Hallazgos: Tráquea y bronquios principales permeables, de calibre normal. Traqueocele en la pared posterolateral del tercio superior de la tráquea, sin cambios Pequeño nódulo del segmento medial del lóbulo medio de similar tamaño (168). No se observa nuevos nódulos. Persiste el área de tenue vidrio y retículo en el segmento basal medial del lóbulo inferior derecho, sin variación. Sin condensación, derrame pleural ni neumotórax. Corazón de tamaño normal. Sin derrame pericárdico. Grandes vasos mediastínicos de trayecto y calibre normal. Pequeñas placas de ateroma calcificadas en aorta. No se observa linfonodos mediastínicos mayores de 10 mm. Esqueleto torácico sin lesiones infiltrativas ni traumáticas evidentes. Leve espondilosis de columna vertebral dorsal. Nódulos hipodensos tiroideos bilaterales. Reservorio de quimioterapia la región pectoral izquierda, con extremo distal en vena cava superior. Pequeña malformación vascular en la língula, sin cambios.
Impresión: Nódulo del lóbulo medio de similares características. Ateromatosis aórtica. Estudio sin cambios significativos respecto al previo.